Informe de TC de tórax
Hallazgos: Tráquea y bronquios principales permeables. Enfermedad pulmonar difusa fibrosante caracterizada por: retículo intralobulillar, engrosamiento de los septos interlobulillares y bronquiolectasias por tracción. Dichos hallazgos se distribuyen de manera predominantemente subpleural y basal No se observan focos de condensación pulmonar. No se observan nódulos pulmonares mayores a 3mm. Superficie pleural y pericárdica sin alteraciones. Grandes vasos mediastínicos de grosor y trayecto normales. Corazón de tamaño límite superior normal. Linfonodos mediastínicos aumentados de tamaño.
Impresión diagnóstica: Enfermedad pulmonar difusa con elementos de fibrosis, con patrón posible UIP.